Tomografía computada de tórax
Hallazgos: Árbol traqueo-bronquial principal permeable. Pulmones adecuadamente insuflados, sin imágenes de condensación ni nódulos menores de 5 mm. Superficies pleurales y pericardio sin alteraciones. Corazón de tamaño normal. Grandes vasos mediastínicos de trayecto y calibre normales. No se observan linfonodos mediastínicos aumentados de tamaño. Fracturas costales oblicuas de 8ª, 9ª y 10ª costillas izquierdas, la segunda con desplazamiento posterior de su fragmento distal.
Impresión diagnóstica: Fracturas costales izquierdas multiples.